Hallazgos:
Arbol traqueobronquial principal permeable. Persisten múltiples nódulos pulmonares bilaterales de menos de 4 mm., predominando en la periferia de ambos lóbulos inferiores. Pequeño nódulo calcificado en el segmento basal lateral derecho, mide 3 mm. Persiste opacidad plana en base pulmonar derecha de aspecto atelectásico. No observo adenopatías mediastínicas. Aorta y arteria pulmonar de calibre normal. Corazón de tamaño normal. No hay evidencias de derrame pleural ni pericárdico.

Impresión:
Pequeños nódulos pulmonares bilaterales de aspecto inespecifico, de similares carcteristicas a estudio previo.